Informe de TC de tórax
Hallazgos: Examen técnicamente adecuado, con buena opacificación de la arteria pulmonar y sus ramas. No se observan defectos de llene en el árbol arterial pulmonar compatibles con trombos. Tronco de la arteria pulmonar mide 28 mm de diámetro. Relación VD/VI < 1. Grandes vasos mediastínicos sin alteraciones. Multiples adenopatías mediastínicas de hasta 13 mm en su eje menor; prevasculares, paratraqueales superiores e inferiores y en ventana aorto pulmonar, Cardiomegalia, a expensas de las cavidades izquierdas Superficies pleurales y pericardio sin alteraciones. Derrame pleural bilateral leve Árbol traqueo-bronquial principal permeable. Pulmones hipoinsuflados, sin identificarse focos pulmonares sugerentes de focos de condensación. Escaso enfisema a derecha y algunas atelectasias subsegmentarias basales izquierdas.
Impresión: Examen sin evidencias de tromboembolismo pulmonar. Derrame pleural bilateral leve. Adenopatías mediastínicas, inespecíficas. Cardiomegalia.